Tomografía computada de tórax
Hallazgos: Vía aérea principal permeable. No se observa focos de condensación. Cambios de aspecto post tratamiento en lóbulo medio y lóbulo superior derecho, sin variaciones. Los nódulos pulmonares bilaterales de distribución aleatoria en control no muestran variaciones respecto a estudio previo. No han aparecido otros nódulos pulmonares. Algunas imágenes de enfisema paraseptal y centrolobulillar bilaterales. Superficies pleurales y pericardio sin alteraciones. Corazón de tamaño normal. Grandes vasos mediastínicos de trayecto conservado. El tronco de la arteria pulmonar mide 32 mm. Linfonodo hiliar derecho de 10 mm de diámetro menor, sin cambios respecto a estudio previo. No se observa adenopatías mediastínicas. No se observa lesiones óseas infiltrativas. Acuñamiento del cuerpo vertebral L1. Cambios de aspecto secuelar en relación al quinto y sexto arco costales posteriores derechos.
Impresión: Control de nódulos pulmonares bilaterales, sin cambios significativos respecto a estudio previo. Leve enfisema pulmonar. Dilatación del tronco arterial pulmonar. Acuñamiento de L1.